Hallazgos: Al comparar con estudio previo ha disminuido el compromiso alveolar, persistiendo foco de vidrio esmerilado de distribución peribronquial y condensación en el segmento posterior del lóbulo inferior izquierdo. No se observa derrame pleural. Grandes vasos de calibre y configuración normal. Adenopatías paraaórticas sin variaciones. Catéter de quimioterapia en vena cava superior.
Impresión diagnóstica: Hallazgos tomográficos compatibles con neumonía, con disminución del compromiso pulmonar al comparar con estudios anteriores.